Hallazgos: En arteria para el lóbulo inferior y segmentaria en el lóbulo medio se observa fina imagen lineal endoluminal y en arteria del segmento basal anteromedial un pequeño engrosamiento en su bifurcación. Cámaras cardiacas de tamaño normal, sin desviación de septo y con relación VD/VI menor a 1. El tronco de la arteria pulmonar mide 32 mm en su eje mayor. Placas de ateromatosis cálcica aórtica y coronarias. Árbol tráqueo-bronquial principal permeable. Pulmones poco insuflados, sin imágenes de condensación ni nódulos mayores a 3 mm. Moderado enfisema parasepal y centrolobulillar. Existen algunas áreas de atenuación en mosaico, especialmente en los lóbulos inferiores. Imagen de aspecto cicatricial apical izquierda. Moderado derrame pleural bilateral. LInofonodos mediastínicos normales. Corazón de tamaño normal. Mínimo derrame pericárdico. Hernia posteroinferior derecha, con contenido gástrico el se encuentra rotado en su eje cardiopilórico, sin signos de compromiso vascular
Impresión: Examen negativo para tromboembolismo pulmonar agudo. Signos sospechosos de TEP crónico. Aumento de calibre del tronco de la arteria pulmonar. Moderado enfisema paraseptal y centrolobulillar. Moderado derrame pleural bilateral. Hernia posteroinferior derecha, con vólvulo gástrico organoaxial.